INFORME DE TC DE TÓRAX
HALLAZGOS: Escasas imágenes de enfisema. Se observan varios nódulos en el parénquima pulmonar, el de mayor tamaño en el segmento apical del LSD, de 8 mm, de aspecto sólido y con broncograma aéreo, sin cambios. Los otros de menor tamaño en en el LSD y en la cisura izquierda, tampoco muestran variaciones. No han aparecido nuevos nódulos. Grandes vasos mediastínicos de trayecto y calibre normales. Ateromatosis cálcica aórtica y de arterias coronarias. No se observa derrame pleural. No se observan adenopatías mediastínicas, hiliares o parietales. Corazón de tamaño normal. No se observa derrame pericárdico.
IMPRESIÓN: Control de nódulos pulmonares, sin cambios respecto estudio anterior.